TC DE TÓRAX
HALLAZGOS: Examen con adecuada opacificación de la arteria pulmonar y sus ramas. Tenue defecto de llene central en la arteria lobar media, compatible con trombo. El tronco de la arteria pulmonar mide 26 mm. Corazón aumentado de tamaño, con dilatación biventricular y relación VD/VI < 1, sin derrame pericárdico. Aparición de un defecto de llene en la vena innominada, compatible con trombo. Resto de los grandes vasos mediastínicos de calibre normal, permeables. Ya no se observan las cánulas de ECMO. Catéter venoso de inserción periférica izquierdo con extremo distal en el origen de la vena innominada, sin cambios. Se ha retirado el catéter venoso derecho. Mínimo derrame pleural bilateral, de menor cuantía. Vía aérea principal permeable. Tubo traqueal bien posicionado, con extremo distal a 30 mm de la carina. Significativa reexpansión pulmonar bilateral, actualmente sólo con atelectasias subsegmentarias de los lóbulos inferiores. Compromiso pulmonar bilateral multifocal, con similar extensión y menor densidad de los focos de condensación y vidrio esmerilado. No se observan adenopatías. No se identifican lesiones óseas de aspecto agresivo. Sonda enteral con extremo distal infradiafragmático, sin cambios.
IMPRESIÓN DIAGNÓSTICA: Imagen sugerente de tromboembolismo pulmonar para la arteria segmentaria lobar medio, sin evidencias de disfuncion ventricular ni hipertension pulmonar Menor densidad y similar extensión del compromiso pulmonar multifocal. Significativa reexpansión pulmonar bilateral, actualmente con atelectasias subsegmentarias de los lóbulos inferiores. Disminución del derrame pleural bilateral, actualmente laminar. Trombosis de aspecto reciente en la vena innominada. Resto del estudio sin cambios significativos.